Tomografía computada de tórax
Hallazgos: La imagen nodular supradiafragmática derecha corresponde a acumulo de tejido adiposo insinuandose en el plano de la cisura mayor. Arbol traqueo-bronquial principal permeable. Grandes vasos mediastínicos de trayecto y calibre normal. Calcificaciones parietales difusas en la aorta. Pulmones bien insuflados, sin sombras de condensación. Algunas bandas fibróticas y bronquiolectasias por tracción de ubicación subpleural, con predominio en lóbulos medio, apicoposterior del lobulo superior izquierdo, lingular e inferior derecho. Nódulo subpleural, de 5 mm en segmento lateral del lóbulo medio. Nodulo subpleural de 4 mm en el segmento superior del lobulo inferior derecho. No se observa derrame pleural. Linfonodos mediastínicos pretraqueales, uno de ellos de 11 mm el eje menor a nivel precarinal, los restantes todos menores de 10 mm de diámetro. Corazón de tamaño normal. Severa hipercifosis dorsal.
Impresión: Nódulos pulmonares en los segmentos mencionados, de carácter indeterminado. Lesiones fibróticas subpleurales de aspecto cicatricial en lóbulos superior izquierdo, medio e inferior derechos y lingular. Ateromatosis cálcica de la aorta